Hallazgos: Examen técnicamente adecuado, con buena opacificación de la arteria pulmonar y sus ramas. No se observan defectos de llene en el árbol arterial pulmonar compatibles con trombos. Tronco de la arteria pulmonar de 23 mm de diámetro. Ventrículos de tamaño conservado, con relación VD/VI < 1. Aumento tamaño de ambas aurículas. Se identifica trombo mural intracavitario en el ventrículo izquierdo de 32 mm de diámetro. Grandes vasos mediastínicos sin alteraciones. Linfonodos paratraqueales inferiores izquierdos aumentado de tamaño de 13 y 11 mm. Leve derrame pleural bilateral mayor a derecha. Pericardio sin alteraciones. Árbol traqueo-bronquial principal permeable. Pulmones con del vidrio esmerilado bilateral en ambos segmentos basales posteriores y atelectasia del segmento basal posterior derecho y lineales en ambas bases pulmonares, sin imágenes de condensación ni nódulos pulmonares mayores de 5 mm. Esqueleto torácico sin lesiones traumáticas ni infiltrativas evidentes.
Impresión diagnóstica: Examen sin evidencias de tromboembolismo pulmonar. Trombo mural intracavitario en el ventrículo izquierdo. Adenopatías paratraqueales izquierdas. Leve derrame pleural bilateral. Vidrio esmerilado y atelectasias en ambos segmentos basales posteriores.